Hallazgos:
Árbol traqueo-bronquial principal permeable. Pulmones adecuadamente insuflados. Se observa un nódulo pulmonar de 5 mm en el segmento medial del lóbulo medio y un nódulo de 4 en el segmento basal posterior del LID. Quiste de 16 mm en el segmento posterior del LSD. Superficies pleurales y pericardio sin alteraciones. Corazón de tamaño normal. Grandes vasos mediastínicos sin alteraciones. Linfonodo subaórtico de 12 mm de diámetro menor. También se observan linfonodos traqueobronquiales levemente aumentados de tamaño, pero menores de 10 mm. Esqueleto torácico sin lesiones.

Impresión diagnóstica:
Pequeños nódulos pulmonares de naturaleza indeterminada. Adenopatía subaórtica.